TC de tórax

Descripción de hallazgos:
Escasas imágenes de enfisema paraseptal y centrolobulillar. No se observa nódulos ni masas pulmonares. No se observa compromiso intersticial. Discreto aumento de grosor de paredes bronquiales de los lóbulos inferiores. Las estructuras vasculares mediastínicas no presentan alteraciones. No se observa linfonodos mediastínicos aumentados de tamaño. Cámaras cardíacas de tamaño normal. Fractura con callo oseo en el arco anterior de la tercera costilla izquierda.